Informe de TC de tórax
Hallazgos: Arbol traqueobronquial principal permeable. Corazón de tamaño normal. Pericardio sin alteraciones. Aorta y troncos supraaórticos principales permeables, de calibre conservado. Linfonodos mediastínicos sin alteraciones. En el parénquima pulmonar no se identifican focos de condensación. Atelectasias subsegmentarias lineales basales izquierdas. En forma bilateral se identifican múltiples nódulos sólidos pequeños de hasta 4 mm, distribuidos en forma difusa. No identifico derrame pleural ni neumotórax. El examen en ventana ósea no demuestra hallazgos relevantes que consignar.
Impresión: Múltiples nódulos sólidos pulmonares bilaterales de naturaleza indeterminada. Se sugiere controlar.